Informe de TC de tórax

Hallazgos:
Traquea y bronquios principales permeables y de calibre conservado. Lobectomía inferior izquierda. En el segmento anterior del lóbulo inferior derecho se observa un pequeño nódulo de 4 mm. y en el pulmón izquierdo un nódulo de 3 mm., ambos visibles el año 2007, sin variaciones. Opacidad nodular en el lóbulo medio de 6 mm., sin cambios de tamaño. Signos de enfermedad pulmonar intersticial caracterizado por opacidades lineales periféricas, de similares características a las observadas en estudio previo, sin signos significativos de progresión. Engrosamiento pleural izquierdo, más destacado en la región anterior que impresiona haber aumentado levemente al comparar con examen anterior. Grandes vasos de configuración y calibre normal. Corazón de tamaño normal. No se observa linfonodos hiliares o mediastínicos aumentados de tamaño. Glándulas suprarrenales normales. La pared torácica destaca un nódulo de 2 cm. en la mama izquierda, asociado a dos nódulos en la musculatura de la pared torácica de 8 y 14 mm, y un nódulo cutáneo superficial de 1,9 cm. Todos ellos han aumentado de tamaño al comparar con estudio previo No se observan adenopatías axilares. Osteopenia. No se visualizan lesiones óseas.

Impresión:
Enfermedad pulmonar intersticial, sin cambios al comparar con estudio previo del 2007. Pequeños nódulos pulmonares también sin variaciones. Lobectomía del lóbulo inferior izquierdo. Engrosamiento pleural izquierdo. Nódulo mamario izquierdo asociado a nódulos en la pared torácica. Se sugiere estudio histológico.